Informe de TC de tórax

Hallazgos:
Artefacto por movimiento que deteriora la calidad del estudio. Tráquea y bronquios principales permeables. Severo derrame pleural bilateral que determina atelectasias casi completas de ambos lóbulos inferiores, parciales del lóbulo medio y de los lóbulos superiores derecho e izquierdo, estos últimos con compromiso del los segmentos posterior y apicoposterior respectivamente. No se observa neumotórax. No se observa derrame pericárdico. Corazón de tamaño normal. Grandes vasos mediastínicos de calibre y trayecto normales. Diámetro de la arteria pulmonar en valor límite normal (30 mm). Marcada ateromatosis calcificada aórtica. Catéter venoso yugulo-subclavio derecho con extremo distal en aurícula derecha. Marcapasos pectoral izquierdo con electrodo ubicado en ventrículo derecho. Esqueleto torácico sin evidencia de lesiones óseas traumáticas ni destructivas. Riñones con disminución de su tamaño y grosor parenquimatoso.

Impresión:
Severo derrame pleural bilateral asociado a atelectasias casi completas de los lóbulos inferiores y parciales de los superiores y medio. Acentuada ateromatosis aórtica. Signos de nefropatía crónica.